TC de tórax
Descripción de hallazgos: Aorta torácica de calibre normal en todos sus segmentos, por su calibre máximo de 27 mm en la aorta torácica ascendente. Leve ateromatosis calcificada en arco aórtico y porción sinusal. Tronco vasculares supraaórticos de configuración y calibre normal, con tenues calcificaciones en origen de la arteria subclavia izquierda. No identifico arterias bronquiales dilatadas. Tronco de la arteria pulmonar de calibre normal, mide 22 mm de diámetro. Corazón de tamaño normal. No se observan adenopatías mediastínicas. Superficies pleurales y pericardio sin alteraciones. Árbol traqueo-bronquial principal permeable. Escaso contenido en tráquea y bronquio fuente derecho. En el segmento apical del lóbulo superior izquierdo se observa un foco de opacidad en vidrio esmerilado que margina pequeñas áreas de relleno alveolar, asociando engrosamiento de los septos. No se identifican otras imágenes de condensación ni nódulos de aspecto sospechoso. Esqueleto torácico sin lesiones infiltrativas evidentes. Incidentalmente se observa disminución de la densidad hepática compatible con esteatosis y una lesión focal hepática hipervascular en el segmento hepático VI, sólo visible parcialmente y no caracterizable en este estudio.
Impresión: Imagen de relleno alveolar y en vidrio esmerilado en lóbulo superior izquierdo, que dado antecedentes puede corresponder a un foco de hemorragia alveolar. Un origen inflamatorio infeccioso también puede ser considerado. Leve ateromatosis aórtica y de vasos supraaórticos.